TC de tórax

Descripción de hallazgos:
Árbol traqueo-bronquial principal permeable. Bronquiectasias aisladas en el lóbulo medio. Enfisema paraseptal y centrolobulillar, con algunas bulas de hasta 15 mm, de predominio en segmentos apicales de los lóbulos superiores, asociado a engrosamiento pleural y septal. Cambios cicatriciales en el segmento posterior del lóbulo superior derecho y a ambas regiones apicales. No se observa imágenes de condensación. Opacidad nodular de morfología triangular en el lóbulo inferior derecho, rodeada tenue halo de vidrio esmerilado. (imagen 168) Opacidad triangular de 8 mm en el segmento superior del lóbulo inferior derecho (imagen 114). No se observa derrame pleural ni pericárdico. Corazón de tamaño normal. Grandes vasos mediastínicos de trayecto y calibre normal. No se observan linfonodos mediastínicos aumentados de tamaño. Esqueleto torácico sin lesiones traumáticas ni infiltrativas evidentes.

Impresión:
Enfisema pulmonar. Bronquiectasias aisladas en el lóbulo medio. Opacidades nodulares en el lóbulo inferior derecho, inespecíficas. Por seguridad se sugiere controlar.